DESCRIPCIÓN DE HALLAZGOS: Árbol traqueo-bronquial principal permeable. Algunas secreciones mucosas traqueales. Bulas biapicales de hasta 12 mm. Pequeño foco de condensación marginado por vidrio esmerilado en el segmento superior del lóbulo inferior izquierdo, adyacente al cual se identifica un trayecto enfisematoso de las partes blandas la pared torácica, lo que sugiere una pequeña laceración pulmonar. Pequeños nódulos menores de 4 mm y de morfología triangular en el lóbulo superior derecho (imagen 122 y 150) y otro adosado en segmento basal lateral del lóbulo inferior derecho, con aspecto de linfonodos intrapulmonares. Leve derrame pleural izquierdo con densidad hemática, asociando algunas opacidades en vidrio esmerilado periféricas y bandas atelectasicas ipsilaterales. Leve neumotórax izquierdo, sin desplazamiento significativo de las estructuras mediastínicas. Corazón de tamaño normal. Pericardio sin alteraciones. Grandes vasos mediastínicos de calibre y trayecto conservados. No se observa linfonodos mediastínicos aumentados de tamaño. No se identifica lesiones óseas traumáticas ni infiltrativas evidentes. Leve enfisema de las partes blandas de la pared torácica izquierda y cervical ipisilateral.
IMPRESIÓN: Leve hemoneumotórax izquierdo y enfisema de las partes blandas de la pared torácica y cervical ipsilateral. Pequeña laceración pulmonar en segmento superior del lóbulo inferior izquierdo. Bulas enfisematosas apicales bilaterales.